TC de tórax

Hallazgos:
Examen limitado por abundante artefacto de movimiento respiratorio y adquisición en espiración. Árbol traqueo-bronquial principal permeable. Pulmones hipoinsuflados, con un pequeño foco de condensación periférico en el segmento anterior del lóbulo superior derecho. No se observan nódulos sospechosos en estas condiciones. Nódulo calcificado de 6 mm en segmento basal anteromedial del lóbulo inferior izquierdo, benigno. Superficies pleurales y pericardio sin alteraciones. Corazón impresiona aumentado de tamaño. Calcificaciones coronarias y en plano valvular aórtico. Grandes vasos mediastínicos de trayecto normal. Ateromatosis calcificada de aorta torácica. Dilatación hasta 38 m de la aorta descendente proximal. No se observan linfonodos mediastínicos aumentados de tamaño, hay algunos calcificados. Cambios degenerativos de la columna dorsal. No se visualiza el lóbulo tiroideo derecho. Imagen focal hipodensa esplénica de 28 mm, de mayor tamaño que en examen previo. Nódulo hiperdenso de 13 mm, bien delimitado en los plano cutáneo y adiposo subcutáneo del hipocondrio derecho, de mayor tamaño.

Impresión:
Pequeño foco de condensación en lóbulo superior derecho, compatible con foco neumónico. Ateromatosis aortocoronaria. Lesión focal esplénica y nódulo subcutáneo en hipocondrio derecho de naturaleza indeterminada, de mayor tamaño que en TC previa.